Tomografía computada de tórax
Hallazgos: Masa central en el lóbulo superior derecho de contornos mal definidos que amputa el bronquio fuente e invade el mediastino confundiéndose con una masa confluente de adenopatías paratraqueales y subcarinales. La arteria pulmonar derecha se observa invadida por esta masa, así como la vena pulmonar superior, evidenciándose un defecto de llenado hacia la aurícula que puede corresponder a trombo a invasión tumoral.. En el segmento apical del lobulo superior derecho se observa además una masa excavada de 5.4 cm de diámetro, contactando en una extensión de aproximadamente 3.2 cm de diámetro con la pared torácica. En este lóbulo se observa imágenes de aumento de grosor del intersticio axial peribroncovascular y periférico, asi como algunos nódulos, el mayor de ellos de aproximadamente 10 mm de diámetro. La masa de adenopatías comprime en forma importante la vena cava superior, sin ocluirla completamente. Se aprecia abundante circulación colateral a través de la vena mamaria interna derecha y la vena intercostal superior derecha, la cual drena hacia la vena ácigos. El cayado de la vena ácigos se observa obliterado por la masa antes descrita. Adenopatías mediastinicas paratraqueales superiores e inferiores izquierdas. Masa suprarrenal derecha de aproximadamente 6 cm de diámetro compatible con metastasis. Cámaras cardiacas de tamaño normal. Derrame pleural laminar a derecha.
Impresión: Lesión neoplásica del lóbulo superior derecho con amputación del bronquio fuente e invasión mediastínica. Adenopatías mediastinicas ipsi y contralaterales a la lesion pulmonar. Obstrucción parcial de la vena cava superior. Signos sugerentes de linfangitis carcinomatosa en el lobulo superior derecho. Masa de la glandula SSRR derecha compatible con metastasis.